Tomografía computada de tórax
Hallazgos: Vía aérea central principal permeable. No identifico focos de condensación. Nódulos pulmonares sólidos de 5 y 6 mm en segmentos superior y basal posterior del lóbulo inferior derecho. No identifico otros nódulos pulmonares mayores de 5 mm. Nódulo calcificado en segmento superior del lóbulo inferior derecho. Leve retículo periférico subpleural asociado a tenue vidrio esmerilado, de predominio en lóbulos superiores y en segmentos superiores de ambos lóbulos inferiores. Pequeñas bronquiolectasias, algo mayores en lóbulos superiores y lóbulo medio. No se observa panalización ni bronquiectasias significativas. Superficies pleurales y pericardio sin alteraciones. Corazón de tamaño normal. Abundantes calcificaciones en vasos coronarios. Aorta torácica y tronco de la arteria pulmonar de calibre normal. Calcificaciones parietales aórticas y en troncos supraaórticos. Linfonodos mediastínicos de tamaño conservado. Esqueleto torácico sin lesiones agresivas evidentes. Secuelas de fractura del cuarto, quinto y sexto arco costal anterior derechos. Disminución difusa de la densidad ósea.
Impresión: Patrón reticular periférico y opacidades en vidrio esmerilado, que pueden estar en contexto de enfermedad pulmonar difusa, de extensión limitada y sin caracteres de especificidad. Ateromatosis aórtica, coronaria y de vasos supraaórticos. Nódulos pulmonares, inespecíficos. Secuelas de fracturas costales derechas.